HALLAZGOS:
En el parénquima pulmonar se observan signos de una enfermedad pulmonar intersticial difusa con fibrosis, caracterizada por predominio de panalización, bronquiectasias por tracción y opacidades lineales corticales subpleurales, de predominio basal, con aspecto de una neumonia intersticial usual. No se observan nódulos ni focos de condensación. Grandes vasos de configuración y calibre conservado. Corazón aumentado de tamaño. Linfonodos mediastínicos aumentados de tamaño, el mayor de ellos de 11 mm ubicado en situación paratraqueal derecha. Ateromatosis aórtica y de arterias coronarias. Nódulo suprarrenal derecho de 2,6 cm de diámetro, de baja densidad, con aspecto de un adenoma.

IMPRESIÓN DIAGNÓSTICA:
Enfermedad pulmonar intersticial compatible con neumonia intersticial usual. Ateromatosis aórtica y de arterias coronarias. Corazón aumentado de tamaño. Nódulo suprarrenal derecho con aspecto de un adenoma.